INFORME DE TC DE TÓRAX
HALLAZGOS: Árbol tráqueo-bronquial principal permeable. Algunas zonas con bronquiectasias quisticas en pulmón izquierdo, sin cambios significativos. Leve enfisema centrolobulillar en lóbulo superior ipsilateral. Fenómenos atelectásicos subsegmentarios en lóbulo superior izquierdo y leve condensación peribronquial sin cambios No se observan imágenes de condensación ni derrame pleural. Nódulos pulmonares bilaterales, se mantienen estables con respecto a control previo de mayo 2014, algunos con leve disminución de tamaño. La lesión de mayor tamaño en el segmento basal posterior del lóbulo inferior derecho ha disminuido significativamente, mide actualmente no mas de 10 mm y medía 25 mm en el examen anterior. Adenopatías supraclaviculares izquierdas de menor tamaño que en estudios previos. Adenopatía paraaortica derecha de menor tamaño. Grandes vasos mediastínicos de trayecto normal. Tronco de la arteria pulmonar de calibre aumentado hasta 31 mm. Aorta ascendente de 37 mm y Aorta descendente de 27 mm. Corazón de tamaño normal. Persiste pequeña hernia hiatal. No se observan lesiones óseas destructivas.
IMPRESIÓN: Disminución de tamaño del nódulo dominante del LID. Resto sin cambios. Disminución de tamaño de adenopatías supraclaviculares y para-aórtica derecha. Enfisema pulmonar y bronquiectasias quísticas sin cambios.